TOMOGRAFÍA COMPUTADA DE TÓRAX
HALLAZGOS: Examen técnicamente adecuado, con buena opacificación de la arteria pulmonar y sus ramas. Se identifican defectos de llene centrales asociados a dilatación de arterias bronquiales segmentarias para ambos lóbulos superiores y de segmentos superior y basal posterior del lóbulo inferior derecho compatibles con trombos agudos. Tronco de la arteria pulmonar de 27 mm de diámetro. Cámaras cardiacas de tamaño conservado, con relación VD/VI < 1. Grandes vasos mediastínicos sin alteraciones. No se observan linfonodos mediastínicos aumentados de tamaño. Derrame pleural laminar a derecha. Pericardio sin alteraciones. Árbol traqueo-bronquial principal permeable. Atelectasias subsegmentarias bibasales de mayor magnitud a derecha. No se identifican imágenes de condensación ni nódulos sospechosos. Esqueleto torácico sin lesiones traumáticas ni destructivas.
IMPRESIÓN: Signos de tromboembolismo pulmonar agudo bilateral de ramas segmentarias según lo descrito, sin signos de sobrecarga ventricular derecha.